Informe de TC de tórax

Descripción de hallazgos:
Se obtiene contraste adecuado de la arteria pulmonar y sus ramas. No se observa artefactos de movimiento. Tronco de la arteria pulmonar de calibre normal (2,3 cm). Defectos de llene parcialmente oclusivos compatibles con trombo en rama izquierda de la arteria pulmonar, extendiendose parcialmente hacia ramas del lobulo superior y rama interlobar. Camaras cardiacas de tamaño normal. Relacion VD/VI de 1,2 Árbol tráqueo-bronquial principal permeable. Grandes vasos mediastínicos de trayecto y calibre normal. Pulmones bien insuflados, sin sombras de condensación ni nódulos. No se observa derrame pleural. No se observa linfonodos mediastínicos aumentados de tamaño. Hernia hiatal.

Impresión:
Tromboembolismo pulmonar. Relación VD/Vi mayor a 1- ¿sobrecarga VD?